TOMOGRAFÍA COMPUTADA DE TÓRAX

HALLAZGOS:
Se obtuvo adecuada opacificación del tronco y la rama de la arteria pulmonar con inyección de contraste endovenoso, no demostrando defectos de llene que sugieran la presencia de trombo. La aorta torácica es de calibre normal con ateromatosis leve del arco. Corazón de tamaño normal. No hay derrame pleural ni pericárdico. Adenopatías mediastínicas paratraqueales inferiores, subcarinales y en los hilios pulmonares. Compromiso pulmonar difuso caracterizado por bronquiolectasias por tracción, opacidades reticulares de distribución tanto peribroncovascular, cortical, en lóbulos superiores e inferiores, donde predomina a izquierda. No observo panalización. Respecto a control previo disponible existe leve incremento de la alteración intersticial descrita. Aumento de tamaño del tiroides la que muestra un nódulo parcialmente intratorácico dependiendo del istmo. Ensanchamiento mediastínico dado por incremento del tejido adiposo hacia anterior.

IMPRESIÓN:
Enfermedad pulmonar difusa con signos de fibrosis la cual ha progresado levemente respecto a control previo, plantea un patrón de neumonia intersticial no específica en relación a su enfermedad de base, si bien también puede ser secundario a drogas. Lipomatosis mediastínica. Adenopatías mediastínicas. Bocio nodular con componente intratorácico.